Tomografía computada de tórax
Hallazgos: Tráquea y bronquios principales permeables. En el parénquima pulmonar persiste compromiso difuso, de similares características que en el estudio previo, compatible con una enfermedad intersticial, de caracteres inespecíficos. Segmento posterior del lóbulo inferior derecho hay nódulo de 1,9 cm, que en el estudio previo medía 1,3 cm. Segmento basal lateral del lóbulo inferior izquierdo hay nódulo de 22 mm, que en el estudio previo medía 17 mm. En el segmento basal posterior de este mismo lóbulo (LII) se advierte un nódulo de 10 mm, que en el estudio medía 10 mm. Hay varios nódulos densamente calcificados en ambos campos pulmonares. No observo focos de condensación. En el mediastino no se observa adenopatías. Estructuras vasculares mediastínicas de calibre normal. Extensas calcificaciones y placas de ateroma no calcificados en la aorta torácica. No observo alteraciones pericárdicas. No observo derrame pleural.
Impresión: Control de Ca renal. Aumento de tamaño de la mayoría de los nódulos pulmonares. /addendum 3/8/2010 Addendum escrito por: Addendum: A petición del medico tratante se compara el tamaño de otros dos nódulos pulmonares, uno de ellos en el segmento medial del lobulo medio de 5 mm de diámetro (medía 5 mm) y otra en el segmento basal medial del lobulo inferior derecho que medía 5 mm y actualmente mide 6 mm. ado /